TOMOGRAFÍA COMPUTADA DE TÓRAX
HALLAZGOS: Vía aérea central permeable. Parénquima pulmonar adecuadamente insuflado, no presenta imágenes de condensación, ni evidencia alteración de tipo intersticial. Nódulo de 4 mm del lóbulo medio (imagen 100). Nódulo subpleural de 4 mm de lóbulo inferior izquierdo (imagen 238). Los nódulos descritos no han variado, tienen características de posible linfonodo, y no observo nuevos nódulos. Superficies pleurales, pericardio sin alteraciones. Corazón y grandes vasos mediastino de calibre y trayecto normales, no presenta adenopatías mediastínicas. Aspecto de trombosis crónica no recanalizada de la vena yugular interna derecha, y representación filiforme de la vena yugular interna izquierda. Reservorio en pared torácica superior izquierda, con extremo de catéter en la vena cava superior, que es permeable. No observo lesiones óseas destructivas.
IMPRESIÓN: Pequeños nódulos pulmonares, que permanecen estables.